Tomografía computada de tórax
Descripción de hallazgos: Focos de relleno alveolar bilaterales, con broncograma aéreo, de distribución peribronquial y subpleural. En el lobulo inferior derecho se asocia a importante disminución de volumen. Se observa aumento del grosor peribronquial en forma difusa. Además se visualiza obliteración de bronquios segmentarios basales derechos. Nódulo calcificado de 4mm de diámetro en el segmento superior del lóbulo inferior derecho. Nódulo calcificado de 3mm de diámetro en el segmento anterior del lóbulo superior derecho No se observa derrame pleural. No se observa linfonodos mediastínicos aumentados de tamaño. Corazón de tamaño normal. Dos nódulos tiroideos de 34 x 24mm a derecha y otro de 16 x 15mm a izquierda. Estructura ósea sin alteraciones Grandes vasos mediastínicos de trayecto y calibre normal. Aorta con calcificaciones parietales.
Impresión: Los hallazgos descritos pueden estar en el contexto de una neumonia en organización criptogenica (COP) o secundaria. Los diagnósticos diferenciales a considerar son un Ca bronquioloalveolar multifocal y linfoma pulmonar. Dos nódulos pulmonares calcificados de aspecto benigno. Nódulos tiroideos.